TOMOGRAFÍA COMPUTADA DE TÓRAX

HALLAZGOS:
Examen técnicamente adecuado, con buena opacificación de la arteria pulmonar y sus ramas. No se observan defectos de llene en el árbol arterial pulmonar compatibles con trombos. Tronco de la arteria pulmonar de 30 mm de diámetro. Cámaras cardiacas de tamaño conservado, con relación VD/VI < 1. Ateromatosis calcificada de arterias coronarias. Aorta de calibre y trayecto conservados, leve ateromatosis aórtica. Disminución de tamaño de la condensación cavitada en el segmento apical de lóbulo superior derecho, con leve aumento del tamaño de la cavitación con contenido aéreo comunicada al bronquio para el segmento anterior, mide actualmente 32 mm (previo 30 mm). En esta misma zona ha aparecido una segunda cavitación de contenido aéreo, la cual se comunica con la primera, mide 16 mm y atelectasia subsegmentaria con secundaria a bronquiolectasias por tracción. Ha disminuido el engrosamiento bronquial para el lóbulo superior, persistiendo el engrosamiento septal liso difuso interlobulillar. Disminución de tamaño de los nódulos pulmonares en la língula el cual mide 7 mm (imagen 241), del segmento superior del lóbulo inferior derecho de 7 mm (imagen 171) en el segmento anterior del lóbulo superior derecho en el cual ha aparecido una imagen cistoídea, mide 11 mm. Por otra parte han aparecido algunas opacidades nodulares con vidrio esmerilado de predominio peribronquiales hiliares bilaterales mayores a izquierda, algunas cavitadas y en "halo reverso", además de un nódulo de relleno alveolar en el segmento anterior de lóbulo inferior derecho (imagen 242). También han aparecido pequeños nódulos centrolobulillares, algunos en árbol en brote principalmente en el lóbulo inferior derecho. Disminución del derrame pleural bilateral en mayor grado a izquierda, este último impresiona estar loculado. Catéter venoso yugular derecho con extremo distal en vena cava superior, sincambios. Persiste linfonodo retrotraqueal de 8 mm en el diámetro menor, inespecífico. Esqueleto torácico sin lesiones infiltrativas evidentes. El resto del estudio no ofrece otros nuevos hallazgos de relevancia que consignar.

IMPRESIÓN:
Examen sin evidencias de tromboembolismo pulmonar. Disminución del tamaño de la condensación cavitada del lóbulo superior derecho, con aparición de una segunda cavitación y atelectasia subsegmentaria. Aparición de opacidades nodulares en vidrio esmerilado perihiliares bilaterales que pueden ser de origen infeccioso, considerar germen oportunista, dentro de estos pneumocystis o aspergilus. Signos de bronquiolitis infecciosa. Disminución del derrame pleural bilateral.